Tomografía computada de tórax

Hallazgos:
Aumento de tamaño de las lesiones pulmonares previamente existentes. Una ubicada en el segmento anterior del lóbulo superior derecho en situación para-traqueal medía 2.5 cm y actualmente mide 5.8 cm de diámetro en el eje mayor, invadiendo además el mediastino y la pared lateral de la tráquea. El nódulo del segmento anterior del lóbulo superior derecho para-cardiaco que medía 2.1 cm actualmente mide 4.6 cm e invade mediastino Numerosos nódulos pulmonares nuevos, de distintos tamaños Ha aparecido además un extenso derrame pleural a derecho y de menor cuantía a izquierda y varias lesiones nodulares de base pleural a derecha. Aumento de tamaño del conglomerado de adenopatias mediastínicas subcarinales. Mide aproximadamente 4.3 cm de diámetro en el eje mayor. Grandes vasos mediastínicos sin alteraciones. Cámaras cardiacas de tamaño normal. Catéter de quimioterapia con su extremo distal en vena cava superior.

Impresión:
Control de Ca de recto etapa IV. Se observa signos de progresión de la enfermedad.